Hallazgos: Examen técnicamente adecuado, con buena opacificación de la arteria pulmonar y sus ramas. No se observan defectos de llene en el árbol arterial pulmonar compatibles con trombos. Leve neumomediastino Tronco de la arteria pulmonar de 24 mm de diámetro. Cámaras cardiacas de tamaño conservado, con relación VD/VI < 1. Grandes vasos mediastínicos sin alteraciones. Catéter venoso yugular derecho con extremo distal en segmento distal de la vena yugular. No se observan linfonodos mediastínicos aumentados de tamaño. Leve derrame pericárdico. Árbol traqueo-bronquial principal permeable. No se observan imágenes de condensación ni nódulos. Atelectasia completa de ambos lóbulos inferiores. Moderado a severo derrame pleural bilateral. Bocio difuso y nódulo tiroideo de 20 mm de diámetro. Leve neumoperitoneo en segmentos abdominales visibles. Segmentectomía hepática derecha. Leve dilatación de la via biliar de hasta 8 mm. Ha aparecido nódulo suprarrenal derecho de 3 cm y 57 UH. Corchetes de laparotomía abdominal media.
Impresión: Examen sin evidencias de tromboembolismo pulmonar. Neumomediatino. Atelectasia completa de ambos lóbulos inferiores. Moderado a severo derrame pleural bilateral. Leve derrame pericárdico. Bocio difuso y nódulo tiroideo, se sugiere estudio con ecografía. Signos de hepatectomía en segmentos visibles abdominales. Ha apaerecido nodulo suprarrenal no visible en estusio previo de julio 2014, se sugiere estudio dirigido.